TC de tórax

Hallazgos:
Árbol traqueo-bronquial principal permeable. No se identifica imágenes de condensación ni nódulos de carácter sospechoso. Superficies pleurales y pericardio sin alteraciones. Corazón de tamaño normal. Grandes vasos mediastínicos de trayecto y calibre normales. No se observa linfonodos mediastínicos aumentados de tamaño. Esqueleto torácico sin lesiones traumáticas ni infiltrativas evidentes.

Impresión:
Examen sin hallazgos de significado patológico.